Informe de TC de tórax

Hallazgos:
Árbol tráqueo-bronquial principal permeable. Grandes vasos mediastínicos de trayecto y calibre normal. Pulmones bien insuflados, sin sombras de condensación. Pequeña imagen quistica bilobulada de 6 mm de diámetro en el segmento posterior del lobulo superior derecho, sin cambios. Nódulo de 4 mm de diámetro en el segmento basal anterior del lobulo inferior derecho, sin cambios. No se observa derrame pleural. No se observa linfonodos mediastínicos aumentados de tamaño. Corazón de tamaño normal.

Impresión:
Pequeño nodulo pulmonar e imagen quistica del lobulo superior derecho, sin cambios con respecto a tomografia computada previa.